Informe de TC de tórax
Hallazgos: Examen técnicamente adecuado, con buena opacificación de la arteria pulmonar y sus ramas. No se observan defectos de llene en el árbol arterial pulmonar compatibles con trombos. Tronco de la arteria pulmonar de 25 mm de diámetro. Cámaras cardiacas de tamaño conservado, con relación VD/VI < 1. Grandes vasos mediastínicos sin alteraciones. No se observan linfonodos mediastínicos aumentados de tamaño. Superficies pleurales y pericardio sin alteraciones. Árbol traqueo-bronquial principal permeable. Enfisema parasepatal y en menor medida centrolobulillar, con imágenes bulas de hasta 34 mm, de predominio en ambos lóbulos superiores. Atelectasias subsegmentarias en ambos lóbulos inferiores, medio y língula. No se observan imágenes de condensación. Nódulo sólido de 9 mm subpleural paracardíaco en el segmento anterior del lóbulo superior izquierdo, nodulo peribronquial de 8 mm en LSD. Granulomas calcificados de hasta 4 mm en el lóbulo superior izquierdo. Esqueleto torácico sin lesiones traumáticas o sustitutivas.
Impresión diagnóstica: Examen negativo para tromboembolismo pulmonar. Enfisema pulmonar moderado a severo. Atelectasias subsegmentarias basales bilaterales. Nódulos pulmonares indeterminados.